Hallazgos: La tráquea y ambos bronquios principales se ven permeables. Atelectasia cicatricial y múltiples bronquiectasias que reemplazan el parénquima pulmonar del lóbulo inferior derecho. Broncoestenosis en el origen del bronquio lobar para el lóbulo medio el cual se encuentra hiperinsuflado y con disminución de la trama vascular. En el segmento anterior del lóbulo superior derecho se encuentra una opacidad pulmonar bien delimitada en contacto con la cisura, que mide 2,7 cm y presenta una región central levemente hipodensa sugerente de necrosis, también contacta la pleura mediastínica. El tronco de la arteria pulmonar se encuentra aumentado de calibre, hasta 3 cm. Hay un defecto de llene central en la rama lobar del lóbulo superior derecho, y un defecto de menor tamaño en una rama segmentaria del lóbulo inferior derecho. Arteria aorta de calibre normal. Corazón de tamaño normal. No hay derrame pleural, ni pericárdico. Abundantes adenopatías mediastínicas paratraqueales superiores, inferiores, subcarinales y aortopulmonares, también en el hilio pulmonar derecho. Adenopatía yugular inferior derecha de unos 2,8 cm que comprime la vena yugular derecha.
Impresión diagnóstica: Masa pulmonar periférica del lóbulo superior derecho. Abundantes adenopatías cervicales inferiores, mediastínicas e hiliares bilaterales. Atelectasia cicatricial del lóbulo inferior derecho, bronquiectasias y áreas de bronquiolitis obliterativa compatible con secuelas post infecciosas, que predominan a derecha. Tromboembolismo pulmonar. Compresión tumoral por adenopatías de la vena yugular derecha.